TOMOGRAFÍA COMPUTADA DE TÓRAX

DESCRIPCIÓN DE HALLAZGOS:
Vía aérea principal permeable con algunas secreciones en su interior. No se observa focos de condensación.Atelectasia parcial del lóbulo medio. Persiste sin cambios el nódulo de 5 mm en el segmento inferior de la língula. (Imagen 182). No han aparecido nuevos nódulos. Superficies pleurales y pericardio sin alteraciones. Corazón de tamaño normal. Calcificaciones coronarias. Grandes vasos mediastínicos de calibre y trayecto normales. Placas de ateroma calcificadas en la aorta y en vasos supraaórticos. No se observa linfonodos mediastínicos aumentados de tamaño. Esqueleto torácico sin lesiones traumáticas ni infiltrativas evidentes. Leve aumento de densidad del tejido adiposo subcutáneo de la región posterior del hombro izquierdo, en contexto de cambios post quirúrgicos, sin cambios. Pequeño nódulos tiroideos hipodensos bilaterales y un nódulo calcificado en el lóbulo derecho. Vesícula biliar con un cálculo calcificado.

IMPRESIÓN:
Nódulo pulmonar izquierdo de naturaleza indeterminada, sin cambios. Ateromatosis aortocoronaria y de vasos supraaórticos. Nódulos tiroideos. Colecistolitiasis.